Tomografía computada de tórax

Descripción de hallazgos:
Árbol traqueo-bronquial principal permeable. Pulmones sin imágenes de condensación. El nódulo sólido de bordes espiculados ubicado en el segmento posterior del lóbulo superior derecho ha aumentado de tamaño, mide 9 mm (imagen 133) y medía 8 mm. El nódulo sólido ubicado en el segmento basal posterior del lóbulo inferior derecho mide 5 mm (imagen 266), sin cambios respecto a estudio previo. El nódulo del segmento apicoposterior de lóbulo superior izquierdo ha aumentado de 3 a 4 mm (76). No han aparecido otros nódulos. Pequeñas calcificaciones el segmento lingular inferior y en el lóbulo medio. Cisura accesoria como variante anatómica en el lóbulo superior izquierdo. Pequeña placas calcificadas pleurales bilaterales, sin cambios. Pericardio sin alteraciones. Corazón con leve dilatación de la aurícula izquierda. Ateromatosis cálcica coronaria y del plano valvular aórtico y mitral. Llama la atención asimetría en las ramas pulmonares, con dilatación aneurismática de la rama izquierda hasta 33 mm. Estenosis del segmento proximal de la vena subclavia derecha y de una parte de la vena cava superior, asociado a desarrollo de extensa circulación colateral venosa en pared torácica y mediastino. Restantes vasos mediastínicos de trayecto y calibre normales. Ateromatosis cálcica aórtica y de vasos supraaórticos. No se observan linfonodos mediastínicos aumentados de tamaño. Esqueleto torácico sin lesiones infiltrativas. Cambios degenerativos de la columna dorsal.

Impresión diagnóstica:
Leve aumento de tamaño del nódulo espiculado del LSD y del LSI. Estabilidad del nódulo sólido del LID. Ateromatosis cálcica aórtica, coronaria y valvular mitral y aórtica. Signos de estenosis de vena cava superior y de vena subclavia derecha proximal. Dilatación de rama pulmonar izquierda.